Tomografía computada de tórax

Hallazgos:
Árbol traqueo bronquial principal permeable. Estructuras vasculares mediastínicas sin alteraciones. No se observa linfonodos mediastínicos aumentados de tamaño. Cámaras cardíacas de tamaño normal. No se observa derrame pericárdico. No se observa derrame pleural. Nódulo calcificado de 3.6 mm en el segmento anterior del lóbulo superior derecho. Nódulo de 2.4 mm en el segmento anterior del lóbulo superior derecho. Nódulo de 3 mm paracisural, en el segmento anterior del lóbulo superior derecho. Nódulo periférico de 4.5 mm en el segmento lateral del lóbulo medio. Nódulo poligonal de 4 mm en la periferia lateral del lóbulo medio. Nódulo de 3.4 mm en el segmento ápico posterior del lóbulo superior izquierdo. No se observan lesiones en el esqueleto visible. En la región axilar izquierda se identifica un linfonodo de 15 mm de diámetro y otros de 12 a 13 mm de diámetro.

Impresión:
Adenopatías axilares izquierdas.